TC DE TÓRAX
HALLAZGOS: Examen técnicamente adecuado, con correcta opacificación del árbol arterial pulmonar. No se observa defectos de llenado en el tronco de la arteria pulmonar ni en sus ramas que sugieran trombosis. El tronco de la arteria pulmonar mide 26 mm. Corazón aumentado de tamaño en forma global, con relación VD / VI menor a 1. No se identifica derrame pericárdico. Grandes vasos mediastínicos de calibre conservado. Como variante se observa nacimiento de la arteria vertebral izquierda a partir de arco aórtico. Ateromatosis calcificada aórtica. No hay cambios en la masa ubicada en el lóbulo inferior izquierdo, en lasadenopatías hiliares y mediastínicas bilaterales ni en el derrame pleural izquierdo. Dudoso compromiso osteolítico del aspecto anterior de los cuerpos vertebrales dorsales superiores. El resto del estudio no muestra nuevos hallazgos que consignar.
IMPRESIÓN: Examen sin evidencia de tromboembolismo pulmonar.